Tomografía computada de tórax

Hallazgos:
Vía aérea principal permeable. No se observa focos de condensación. Nódulo paracisural derecho de 4 mm (imagen 83), sin cambios. Persisten dos nódulos pulmonares en el segmento basal lateral del lóbulo inferior izquierdo de 4 y 7 mm (imagen 120), este último con pequeño broncograma aéreo y de mayor tamaño que en examen previo (medía 5 mm). Persisten sin cambios tenues opacidades reticulares periféricas derechas, especialmente en el lóbulo inferior, con algunos pequeños nódulos calcificados. Nódulo calcificado en lóbulo superior izquierdo, benigno. No se observa derrame pleural. Grandes vasos mediastínicos permeables y de calibre normal. Corazón de tamaño normal. Calcificaciones coronarias y en pared aórtica. Linfonodos mediastínicos de tamaño normal. Esqueleto torácico sin lesiones destructivas.

Impresión:
Nódulos pulmonares bilaterales, uno del lóbulo inferior izquierdo de leve mayor tamaño que en examen previo. Resto del examen sin cambios significativos.